TC de tórax
Hallazgos: Examen con artefacto de movimiento, lo que limita la correcta interpretación del examen. Árbol traqueo-bronquial principal permeable. Atelectasias subsegmentarias bibasales. Nódulo de 4 mm en el segmento posterior del LSD, inespecífico. Leve derrame pleural bilateral, asociado a fenómenos atelectásicos pasivos parciales de ambos lóbulos inferiores. Pericardio sin alteraciones. Corazón de tamaño normal. Ateromatosis cálcica en arterias coronarias, más acentuado en la descendente anterior. Leve dilatación del tronco de la aorta ascendente, mide 40 mm, con presencia de múltiples placas de ateroma algunas de ellas calcificadas, pero predominantemente hipodensas e irregulares de aspecto vulnerable a nivel del cayado aórtico, con extensión hacia el tronco braquiocefálico, arteria subclavia izquierda y aorta torácica descendente. Restantes grandes vasos mediastínicos de trayecto y calibre normales. No se observan linfonodos mediastínicos mayores a 10 mm en su eje menor. Esqueleto torácico sin lesiones traumáticas ni infiltrativas evidentes.
Impresión: Leve derrame pleural bilateral, asociado a atelectasias pasivas. Leve dilatación de la aorta ascendente. Ateromatosis aortica, de vasos supraaórticos y arterias coronarias.